TOMOGRAFÍA COMPUTADA DE TÓRAX

HALLAZGOS:
Árbol traqueo-bronquial permeable. Secreciones bronquiales en tráquea. No se observa focos de condensación. Opacidades en vidrio esmerilado en los segmentos basales posterior y anterior del lóbulo inferior derecho, lateral del lóbulo medio y apical de lóbulo superior derecho, algunas nodulares. Pequeño nódulo sólido de 4 mm en el segmento basal lateral del lóbulo inferior izquierdo (imagen 196). Superficies pleurales sin alteraciones, sin derrame. Corazón de tamaño normal. Grandes vasos mediastínicos de trayecto y calibre conservados. Ateromatosis cálcica aortica. No se observa linfonodos mediastínicos aumentados de tamaño. Esqueleto torácico sin lesiones traumáticas ni infiltrativas. Costillas cervicales, como variante anatómica.

IMPRESIÓN:
Focos de vidrio esmerilado bilaterales, inespecíficos. Se sugiere controlar. Pequeño nódulo pulmonar del lóbulo inferior izquierdo de naturaleza indeterminada. Ateromatosis cálcica aortica.